Tomografía computada de tórax
Hallazgos: Vía aérea principal permeable. Engrosamiento bilateral de las paredes bronquiales. No se observa focos de condensación. Atelectasias bibasales. Extenso enfisema de predominio centrolobulillar bilateral. Nódulo de 6 mm en el segmento apical del lóbulo superior derecho (imagen 105). No se observa derrame pleural ni neumotórax. Grandes vasos del mediastino de calibre conservado, con calcificaciones en las paredes de la aorta y troncos supraaórticos. Corazón de tamaño normal. Calcificaciones en arterias coronarias. Linfonodos mediastínicos de tamaño normal. Esqueleto torácico sin lesiones destructivas.
Impresión diagnóstica: Enfisema pulmonar. Pequeño nódulo pulmonar derecho de naturaleza indeterminada. Ateromatosis aorto coronaria.